TC de tórax

Hallazgos:
No se observan flaps de disección, hematomas intramurales ni úlceras penetrantes. Aorta torácica de calibre normal en todos sus segmentos. Placas de ateromas calcificadas a nivel del arco aórtico, aorta descendente y origen de troncos supra aórticos. En particular en el origen de la arteria subclavia izquierda, se observa una placa de ateroma mixta, con un pequeño componente sacular adyacente, compatible con una placa ulcerada. Corazón de tamaño normal, con dilatación de las aurículas. Calcificaciones coronarias. Cambios post quirúrgicos de revascularización miocárdica. Calcificaciones en plano valvular aórtico. Arteria pulmonar de calibre normal, mide 24 mm. No se observan defectos de llene en su interior compatibles con trombos. No se observa linfonodos mediastínicos aumentados de tamaño. No se observan focos de condensación, derrame pleural ni neumotórax. Dos pequeños nódulos poligonales en el lóbulo inferior izquierdo, menores de 5 mm. No se observa nódulos de aspecto sospechoso. Vía aérea central permeable. Alambres de esternotomía continuos. Electrodos epicárdicos.

Impresión:
Ateromatosis cálcica de la aorta y troncos supraaórticos, con placa ulcerada en origen de arteria subclavia izquierda.